Hallazgos: Árbol tráqueo-bronquial principal permeable. Nódulo sólido del segmento posterior del lóbulo superior derecho mide 9 mm y medía 10 mm (imagen 55). El nódulo sólido del segmento superior del lóbulo inferior derecho ha disminuido de densidad, mide 3 mm (imagen 69) y media 4 mm. No se identifican nuevos nódulos ni focos de condensación. Superficies pleurales y pericardio sin alteraciones. Tamaño cardíaco dentro de límites normales. Grandes vasos mediastínicos de calibre y trayecto habituales. Calcificaciones parietales aórticas. No se observan linfonodos hiliares ni mediastínicos mayores a 10 mm. Esqueleto torácico sin lesiones destructivas. Reservorio de quimioterapia en pectoral izquierdo con extremo distal en vena cava superior. Pequeño nódulo hipodenso tiroideo derecho posterior de 4 mm.
Impresión: Discreta disminución de tamaño de los nódulos pulmonares derechos. Ateromatosis aórtica.